Informe de TC de tórax
Hallazgos: Se dispone de examen de 29 de noviembre de 2012, con el cual se compara. HALLAZGOS: En el segmento ápico posterior del lóbulo superior izquierdo persiste un nódulo subpleural de 3 mm (imagen 56). Se han hecho evidentes múltiples nódulos en ambos lóbulos inferiores de entre 3 y 5 mm, el de mayor tamaño en el segmento hacia lateral del lóbulo inferior derecho, mide 7 mm (imagen 147). En mediastino la aorta y la arteria pulmonar son de calibre normal. Corazón de tamaño conservado. No observo adenopatías.
Impresión: Control de neoplasia de colon diseminada, con signos de progresión de la enfermedad por aparición de múltiples implantes pulmonares de predominio en los lóbulos inferiores.